Descripción de hallazgos: Árbol tráqueo-bronquial principal permeable. Han disminuido levemente los signos de edema pulmonar respecto a examen previo. Derrame pleural bilateral de menor cuantía. Persiste sin cambios foco de relleno alveolar en segmento lingular y lóbulos inferiores. Aorta de calibre normal con placas parietales. Ateromatosis de arterias coronarias. Tronco de la arteria pulmonar de calibre aumentado, mide 33 mm. Extensas calcificaciones en el plano válvulas aórtico y mitral. Aumento del tamaño de todas las cavidades cardiacas. Linfonodos mediastínicos aumentados de tamaño sin cambios respecto a examen anterior. Cambios degenerativos y aumento de la cifosis en columna dorsal.
Impresión: Persiste foco de condensación lingular sin cambios. Atelectasia y condensación basales asociados al derrame también sin cambios. Disminución de signos de edema pulmonar y del derrame pleural bilateral. Resto del examen sin cambios significativos respecto a examen previo.